Informe de TC de tórax
Hallazgos: Ha aumentado el engrosamiento mamelonado difuso del pericardio con necrosis central que contacta la pleura y pared torácica izquierdas. Se ha agregado derrame pleural moderado a severo izquierdo, atelectasia subsegmentaria ápicoposterior y segmentaria de la língula y lobar del lóbulo inferior izquierdo. Cámaras cardíacas de tamaño normal. La vena pulmonar inferior izquierda aun se observa comprimida por el engrosamiento pericardico, pero permeable. No se observa signos de edema pulmonar. La tráquea se observa permeable. Adenopatía paracardiaca izquierda de 12 mm de diámetro, Los bronquios fuente, de la língula y del lóbulo inferior izquierdos se observan comprimidos por el aumento de volumen pericardico, con atelectasias según lo descrito.
Impresión diagnóstica: Control de fibrosarcoma pericárdico . Derrame pleural izquierdo moderado a severo y atelectasias de prácticamente la totalidad del pulmón izquierdo.